TOMOGRAFÍA COMPUTADA DE TÓRAX
DESCRIPCIÓN DE HALLAZGOS: Examen técnicamente limitado con presencia de artefactos de movimiento lo que dificulta la evaluación de la trama vascular pulmonar y bronquial mas distal. No se observan defectos de llene en el árbol arterial pulmonar compatibles con trombos. Tronco de la arteria pulmonar de 21 mm de diámetro. Restos de grandes vasos mediastínicos de calibre normales. Aorta elongada con algunas calcificaciones parietales. Cámaras cardiacas de tamaño conservado, con relación VD/VI < 1. Ateromatosis cálcica de arterias coronarias. No se observan adenopatías mediastínicas. Linfonodos paracardiacos bilaterales de hasta 6 mm. Superficies pleurales y pericardio sin alteraciones. Árbol traqueo-bronquial principal permeable. Pulmones hipoinsuflados. No se identifican imágenes de condensación. Atelectasias subsegmentarias en ambos lóbulos superiores. Nódulo pulmonar sólido de base pleural en el segmento basal lateral derecho, de 5 mm (imagen 171) Esqueleto torácico sin lesiones traumáticas ni infiltrativas evidentes. Imagenes de aspecto quístico en el segmento V y IVb hepático, de hasta 10 mm. En la fosa vesicular se identifica una estructura irregular de pared algo engrosada que puede corresponder a la vesícula con cambios residuales. Imágenes de aspecto quístico renales izquierdas de hasta 8 mm.
IMPRESIÓN: Examen sin evidencias de tromboembolismo pulmonar. Nódulo pulmonar de naturaleza indeterminada. Ateromatosis aorto-coronaria. Quistes hepáticos simples. Quistes renales izquierdos de aspecto simple.